Informe de TC de tórax

Hallazgos:
Árbol tráqueo-bronquial principal permeable. Grandes vasos mediastínicos de trayecto y calibre normal. tronco de arteria pulmonar de 27mm. Aorta ascendente mide 32 mm y aorta descendente mide 26 mm. Pulmones bien insuflados, sin imágenes de condensación. Persiste en el LSD un nódulo de 3 mm. En el segmento basal posterior derecho se observa un tenue nódulo en vidrio esmerilado de 4 mm, también sin cambios. No se observa derrame pleural. No se observa linfonodos mediastínicos aumentados de tamaño. Corazón de tamaño normal.

Impresión diagnóstica:
Nódulos pulmonares derechos de naturaleza indeterminada, sin cambios significativos respecto a control de enero del 2011.